TC de tórax

Descripción de hallazgos:
Examen limitado por adquisición en espiración. No se observa focos de condensación. Pequeñas densidades centrolobulillares en vidrio esmerilado en el segmento posterior del lóbulo superior derecho. No se observa neumotórax ni derrame pleural. Grandes vasos mediastínicos de calibre normal. Corazón de tamaño normal. Leve derrame pericárdico. No se identificaron adenopatías. Catéter central derecho de inserción periférica con extremo en vena cava superior. Sin lesiones óseas infiltrativas. Nódulos de Schmörl dorsales inferiores.

Impresión:
Densidades centrolobulillares en el lóbulo superior derecho, que puede ser de origen inflamatorio - infeccioso. Leve derrame pericárdico.